Tomografía computada de tórax
Descripción de hallazgos: Artefactos de movimiento que limitan parcialmente la evaluación. Aorta torácica ascendente aumentada de calibre y de trayecto tortuoso en su porción descendente. alcanza un calibre máximo de hasta 47 mm. Numerosas placas ateromatosas calcificadas predominantemente en arco de la aorta, porción descendente y en vasos supraaórticos, con marcada tortuosidad de ambas carótidas comunes. Las mediadas de la aorta son: Segmento Medida (mm) Anillo valvular aórtico 26 Porción sinusal 45 Unión sino-tubular 42 Aorta ascendente proximal 47 Aorta ascendente distal 46 Arco aórtico 37 Istmo 31 Aorta descendente 32 Aorta infradiafragmática 28 Aorta a la altura del tronco celíaco 25 Aorta a la altura de la arteria mesentérica superior 24 El tronco de la arteria pulmonar mide 28 mm de diámetro. Corazón aumentado de tamaño, a expensas de las cavidades izquierdas. No se observan defectos de continuidad de las paredes septales. Calcificaciones de vasos coronarios y en el plano valvular aórtico. Se identifican algunos de linfonodos mediastínicos paratraqueales inferiores aumentados de tamaño, que miden hasta 10 mm. Pericardio sin alteraciones. No se observa derrame pleural. Árbol traqueo-bronquial principal permeable. No se observan focos de condensación. Bronquiectasias y bronquiolectasias por tracción en el lóbulo medio, língula y en ambos lóbulos inferiores. Finas densidades reticulares bilaterales periféricas asociado a tenues áreas de vidrio esmerilado, de distribución predominante subpleural y con gradiente apico basal. No se observa panalización. En las regiones inferiores se observan artefactos de movimiento que limitan la caracterización de las alteraciones. Numerosos nódulos calcificados bilaterales, de predominio subpleural y particularmente de mayor cuantía en segmentos basales posteriores de los lóbulos inferiores que pueden estar en el contexto de aspiración o de su enfermedad intersticial. algunas quistes enfisematosos bilaterales. Esqueleto torácico sin lesiones de aspecto agresivo. En cortes visibles del abdomen se identifica nefrolitiasis bilateral no obstructiva y quistes renales bilaterales. Pequeña hernia hiatal por deslizamiento.
Impresión diagnóstica: Aneurisma de la aorta ascendente. Ateromatosis aorto -coronaria y de vasos supra-aórticos, con marcada elongación de vasos carotídeos. Signos de enfermedad pulmonar intersticial con elementos de fibrosis, sin hallazgos sugerentes de cambios inflamatorios. Con mayor probabilidad corresponde a una neumonía intersticial usual. Cardiomegalia. Hernia hiatal.